Hallazgos:
Árbol traqueobronquial principal permeable. Parénquima pulmonar sin imágenes de condensación. Algunos nódulos pequeños de hasta 3 mm, sin cambios, en segmento apical del LSD, en el segmento posterior del LSD, segmento medial del LM y en el segmento basal lateral del LII (imágenes 74, 108, 209 y 211). Opacidades en vidrio esmerilado periféricas en el segmento lateral del lóbulo medio, segmentos basales anterior y lateral del lóbulo inferior derecho, basal posterior del lóbulo inferior izquierdo y en la língula, no presentes en examen previo. Superficies pleurales y pericardio sin alteraciones. Corazón de tamaño normal. Grandes vasos mediastínicos de trayecto y calibre normales. Linfonodos paravertebrales y paraesofágico de hasta 8 mm, de similar tamaño que en estudio previo. No se observa adenopatías según criterio de tamaño. No se aprecia lesiones óseas traumáticas ni destructivas. Reservorio de quimioterapia región pectoral anterior derecha, con extremo distal de catéter en vena cava superior. Muy pequeño nódulo hipodenso tiroideo derecho.

Impresión:
Focos de vidrio esmerilado pulmonares bilaterales, puede ser de origen inflamatorio. Resto del examen sin variaciones.